TC de tórax

Antecedentes:
Sospecha de aspergilosis invasiva. Comparación: Tomografía del 6 de octubre de 2019.

Hallazgos:
Vía aérea permeable. Ha disminuido los focos de condensación bilaterales. No se han agregado otros focos. Persiste un leve derrame pleural derecho sin cambios. Aorta de trayecto y calibre normal. Arteria pulmonar de calibre conservado. Corazón normal. Linfonodos hiliares y mediastínicos de tamaño normal. Esófago de grosor conservado. Estructura ósea sin lesiones. Pared torácica sin hallazgos.

Impresión diagnóstica:
Disminución de los focos de condensación bilaterales. Derrame pleural derecho sin cambios.